TOMOGRAFÍA COMPUTADA DE TÓRAX
DESCRIPCIÓN DE HALLAZGOS: Se observan pequeños focos de condensación subsegmentarios en el lóbulo inferior derecho asociado a aumento de grosor del intersticio axial peribroncovascular e intersticio periférico. En el lóbulo superior derecho, comprometiendo fundamentalmente su segmento anterior se observa también imágenes de aumento de grosor del intersticio axial y periférico, con numerosas densidades centro-lobulillares algunas de ellas con configuración en “árbol en brote”. Imágenes similares pero en menor cuantía se observan en el segmento lingular. En ambos pulmones se observa algunos nódulos no calcificados no mayores de 5 a 6 mm. de diámetro. El árbol tráqueo bronquial principal se observa permeable. Se observa numerosos linfonodos mediastínicos paratraqueales, todos menores de 10 mm. en el eje menor. Las estructuras vasculares mediastínicas no presentan alteraciones. Cámaras cardíacas de tamaño normal. No se observa derrame pericárdico. No se observa derrame pleural. También se observa adenopatías en el hilio pulmonar derecho. Imagen aislada de enfisema paraseptal en el lóbulo superior derecho. En ambos lóbulos superiores se observan pequeñas densidades centrolobulillares tenues mal definidas que pueden estar en el contexto de una bronquiolitis respiratoria del fumador.
IMPRESIÓN: Los hallazgos descritos son compatibles con un cuadro infeccioso pulmonar multifocal. No es posible precisar germen con este método.